ANTECEDENTES CLÍNICOS:
Neoplasia de colon etapa IV. Quimioterapia. Se compara con tomografía de abril de 1017.

HALLAZGOS:
Artefactos de movimiento que limita la evaluación en las regiones inferiores. Tráquea y bronquios permeables. Bronquiectasias cilíndricas en el lóbulo medio y língula. La dilatación bronquial de lóbulos inferiores no es evaluable. Persisten los nódulos pulmonares bilaterales. El del lóbulo superior que medía 8,5 mm actualmente mide 7,4 mm y se ha cavitado. El resto de los nódulos evaluables presentan discreto menor diámetro, no mayor de 1 mm. Los nódulos del lóbulo inferior izquierdo se visualizan sólo parcialmente. Persiste la masa pulmonar izquierdo de menor tamaño que en estudio previo, mide 6,3 x 3,1 cm en este control, presenta amplia base pleural y su estructura es heterogénea con uso de contraste endovenoso. Ha aparecido opacidades en vidrio esmerilado peribronquiales en los lóbulos inferiores, que pueden estar en contexto de un compromiso inflamatorio o relacionado al tratamiento con quimioterapia. No se observa derrame pleural. Aorta torácica y arteria pulmonar sin cambios. Corazón de tamaño normal. No se observan linfonodos mediastínicos mayores de 10 mm. Adenopatía hiliar izquierda de 14 mm. Estructura ósea sin lesiones destructivas o infiltrativas.

IMPRESIÓN DIAGNÓSTICA:
Artefactos de movimiento que limitan la evaluación. Nódulos pulmonares, que impresionan de leve menor tamaño. Disminución de tamaño de la masa pulmonar basal izquierda. Opacidades en vidrio esmerilado bibasales que pueden estar en contexto de un compromiso inflamatorio o secundario a la quimioterapia.